Informe de TC de tórax

Descripción de hallazgos:
Tráquea y bronquios principales permeables. Nódulos pulmonares bilaterales, sin cambios con respecto a tomografía previa. No se observa derrame pleural. No se observa linfonodos mediastínicos aumentados de tamaño. Grandes vasos mediastínicos sin alteraciones, salvo algunas placas ateromatosas calcificadas en el arco aórtico. Corazón de tamaño normal.

Impresión diagnóstica:
Múltiples nódulos pulmonares bilaterales, sin cambios con respecto a examen previo.